Tomografía computada de tórax

Hallazgos:
Vía aérea principal permeable. Secreciones en bronquio fuente izquierdo. Tubo endotraqueal con extremo distal a 36 mm de la carina. Moderado derrame pleural bilateral, con densidad de agua, sin signos de loculación, mayor a izquierda. No se observa neumotórax. Atelectasia completa del lóbulo inferior izquierdo y parcial de los lóbulos superior izquierdo e inferior derecho. Grandes vasos del mediastino permeables y de calibre conservado. No hay representación de la vena yugular interna izquierda, ¿trombosis crónica? Corazón de tamaño normal, no se observa derrame pericárdico. Linfonodos mediastínicos normales. Catéteres centrales bilaterales, todos con extremos en vena cava superior (3). Sonda enteral avanzada a estómago. Signos de edema de la pared toracoabdominal. Deformidad de la cabeza humeral derecha. Fracturas costales anteriores bilaterales de aspecto reciente, sin desplazamiento significativo de los segmentos óseos. No se observa lesiones óseas de carácter agresivo.

Impresión:
Moderado derrame pleural bilateral. Atelectasias bilaterales. Fracturas costales bilaterales.